Tomografía computada de tórax

Hallazgos:
Árbol traqueo-bronquial principal permeable. Sin imágenes de condensación, ni nódulos sospechosos. Derrame pleural bilateral leve, asociado a atelectasias bibasales y ascenso del hemidiafragma izquierdo. Cámaras cardiacas de tamaño normal. Pequeño aneurisma del ápex del VI. Derrame pericárdico de leve cuantía. Grandes vasos mediastínicos de trayecto y calibre normales No se observan linfonodos mediastínicos ni axilares aumentados de tamaño Esqueleto torácico sin lesiones traumáticas ni infiltrativas evidentes

Impresión diagnóstica:
Derrame pleural bilateral y pericárdico leves. Atelectasias bibasales. Sin evidencia de foco infeccioso. Pequeño aneurisma del ápex VI